TC de tórax

Descripción de hallazgos:
Árbol traqueo-bronquial principal permeable. Focos de condensación y áreas de atenuación en vidrio esmerilado principalmente en los lóbulos inferiores y en menor medida en el segmento posterior del LSD, segmento apico-posterior del LSI en el LM y la lingula. Derrame pleural bilateral, leve a izquierda y laminar a derecha. Nódulos calcificados en ambos campos pulmonares menores de 3 mm. Pericardio sin alteraciones. Corazón aumentado de tamaño. Esclerosis cálcica en la válvula aortica. Calcificaciones en arterias coronarias. Prótesis valvular mitral. Aorta de calibre y trayecto normal con calcificaciones parietales. Ateromatosis cálcica en vasos supraaórticos. Tronco de la arteria pulmonar aumentado de calibre mide 41 mm. Adenopatías paratraqueales derechas de hasta 11 mm. Secuelas de fractura en el 3° y 4° arco costal derecho. Imagen hipodensa en la plataforma inferior de L1. Sonda marcapaso yugular derecha con extremo distal en aurícula derecha. Catéter venoso yugular izquierdo con extremo distal en vena braquiocefálica izquierda. Aumento de volumen tiroideo con nódulo parcialmente calcificado de 16 mm de diámetro. Hernia hiatal por deslizamiento. Hígado de bordes nodulares, bordes romos y prominencia del lóbulo caudado. Cálculos calcificados en vesícula biliar. Nódulos suprarrenales bilaterales de 16 mm y 8 UH a derecha y 13 mm y 9 UH a izquierda, compatibles con adenomas. Riñones parcialmente visualizados con disminución del grosor cortical. Cálculos menores de 2 mm bilaterales no obstructivos. Imagen hipodensa cortical de 20 mm en el riñón izquierdo. Liquido peritoneal libre.

Impresión:
Focos de condensación pulmonar bilaterales, que dada la evolución impresionan en el contexto de un edema pulmonar. No se puede descartar un proceso infeccioso sobreagregado especialmente en el lado izquierdo. Derrame pleural bilateral leve. Cardiomegalia. Aumento de calibre de la arteria pulmonar que puede estar en contexto de hipertensión pulmonar. Pequeñas adenopatías mediastínicas. Ateromatosis aortica, coronaria y vasos supraaórticos. Signos de daño hepático crónico, asociado a ascitis. Colelitiasis. Signos de nefropatía crónica y nefrolitiasis no obstructiva bilateral. Quiste renal izquierdo de aspecto simple. Hernia hiatal. Bocio y nódulo tiroideo.